Descripción de hallazgos:
Árbol tráqueo-bronquial principal permeable. Campos pulmonares sin imágenes de condensación ni nódulos mayores a 4 mm. Pequeñas imágenes nodulares pulmonares derechas de hasta 3 mm. Grandes vasos mediastínicos de trayecto y calibre normal. Ateromatosis cálcica del arco aórtico y origen de arteria subclavia izquierda. No se observa derrame pleural. Linfonodo paratraqueal inferior derecho de 11mm de diámetro menor. Corazón de tamaño normal. Nódulo tiroideo hipodenso derecho de 6mm de diámetro, con calcificaciones.

Impresión:
Adenopatía paratraqueal inferior derecha, inespecífica. Ateromatosis cálcica aórtica. Nódulo tiroideo derecho.